Antecedentes clínicos:
Miastenia gravis.

Hallazgos:
Vía aérea central permeable. Pequeño engrosamiento sésil en la pared posterior de la tráquea proximal. de aproximadamente 8 mm. Estructuras mediastínica de trayecto y calibre normales. Escasas placas calcificadas las paredes aórticas. Condensación del tronco arteria pulmonar (37 mm). Corazón de tamaño normal. Pericardio fino. Numerosos placas calcificadas en tibia coronaria DA. Pericardio fino. No se observa masa mediastínica. Pequeño nódulo tiroideo izquierdo hipodenso.

Impresión diagnóstica:
Sin evidencia de timoma o hiperplasia tímica. Pequeño engrosamiento sésil de la pared posterior de tráquea proximal.